Informe de TC de tórax
Hallazgos: Examen técnicamente adecuado, con buena opacificación de la arteria pulmonar y sus ramas. No se observan defectos de llene en el árbol arterial pulmonar principal compatibles con trombos. El tronco de la arteria pulmonar mide 23 mm al igual que su rama izquierda principal. La rama principal derecha mide 21 mm. Cámaras cardiacas de tamaño conservado, con adecuada relación ventricular. Pericardio fino, sin derrame. Aorta de calibre normal, con mínima ateromatosis cálcica del arco aórtico. Adenopatías en cadena mamaria izquierda de hasta 8 mm o bien pueden corresponder a circulación venosa tortuosa y dilatada. Resto de los linfonodos mediastínicos menores de 10mm. Moderado derrame pleural bilateral, con densidad líquida y sin signos de loculación. Árbol traqueobronquial principal permeable. Atelectasias subsegmentarias en ambos lóbulos inferiores. Foco de condensación y vidrio esmerilado apical izquierdo. Dos pequeños quistes aéreos de 8 mm en el lóbulo medio. Nódulo sólido de 5mm en segmento basal lateral del LII, inespecífico (imagen 244). No se observan lesiones óseas agresivas en el esqueleto torácico.
Impresión: Examen negativo para tromboembolismo pulmonar. Foco de condensación en LSI, de aspecto inflamatorio infeccioso. Mínima ateromatosis aórtica. Moderado derrame pleural bilateral.